TC de tórax

Hallazgos:
Se logra adecuado contraste a nivel de arteria pulmonar y ramas segmentarias. No se observan defectos de llene sugerentes de trombos. Arteria pulmonar a nivel de la bifurcación de calibre normal, mide 27 mm. No se observa dilatación de arterias bronquiales. Cámaras cardiacas aumentadas de tamaño principalmente de cámaras derechas, con desviación de septo. Vía aérea principal permeable. Grandes vasos mediastínicos de trayecto y calibre normal. No se observa derrame pericardico Múltiples opacidades en vidrio esmerilado y de relleno alveolar bilaterales, de distribución parcheada, con leve predominio hacia las bases, asociadas a dilatación bronquial, las que presentan similar distribución y características que en examen previo, con leve disminución del componente en vidrio esmerilado. Opacidades centrolobulillares de predominio en lóbulos inferiores. Leve derrame pleural izquierdo y laminar a derecha. Linfonodos hiliares y mediastínicos aumentados de tamaño, los de mayor tamaño subcarinales, sin cambios significativos respecto a examen previo.

Impresión diagnóstica:
Examen sin evidencias de tromboembolismo pulmonar. Extenso compromiso pulmonar con patrón de relleno alveolar multifocal, sugerente de neumonia organizada. Leve derrame pleural bilateral.